TC de tórax
Descripción de hallazgos: Tráquea y bronquios principales permeables. Engrosamiento bronquial bilateral de predominio basal asociado a impactaciones mucosas bibasales de predominio derecho. No se identifica imagen de condensación ni nódulos mayores de 5 mm. Opacidades reticulares subpleurales bilaterales de predominio derecho, asociado a algunos quistes aislados. Atelectasias subsegmentarias bilaterales de predominio basal. Enfisema pulmonar centrolobulillar y paraseptal de predominio lóbulos superiores. No se observa derrame pleural. Corazón de tamaño aumentado. Calcificaciones en el plano valvular aórtico y mitral. No se identifica derrame pericárdico. Grandes vasos mediastínicos de trayecto y calibre normales. Ateromatosis calcificada aórtica y coronaria. Como variante anatómica se aprecia arteria carótida común izquierda con origen en tronco braquiocefálico. No se observan linfonodos mediastínicos aumentados de tamaño, con algunos linfonodos hiliares y mediastínicos calcificados. Esqueleto torácico sin lesiones traumáticas ni de aspecto agresivo.
Impresión diagnóstica: Engrosamiento de las paredes bronquiales con impactación mucosa bilateral de predominio basal. Enfisema pulmonar. Ateromatosis aórtica y coronaria.